TC de tórax

Hallazgos:
Árbol traqueo-bronquial principal permeable. Pulmones adecuadamente insuflados, sin imágenes de condensación. Opacidades reticulares periféricas bibasales, con tenue vidrio esmerilado y aisladas bronquiolectasias. No se observa panal. Engrosamiento pleuropulmonar algo retráctil apical derecho, que puede corresponder a cambios post actínicos. Varios nódulos pulmonares sólidos bilaterales, los de mayor tamaño de 8 mm en el segmento basal posterior del lóbulo inferior izquierdo (imagen 254) y de 5 mm en el segmento basal posterior del lóbulo inferior izquierdo (imagen 219). Enfisema pulmonar centroacinar y paraseptal en lóbulos superiores. No se identifica derrame pleural. Corazón de tamaño normal. Pericardio sin alteraciones. Ateromatosis de arterias coronarias. Grandes vasos mediastínicos de trayecto y calibre normales. Ateromatosis aórtica. No se observa linfonodos mediastínicos aumentados de tamaño. Esqueleto torácico sin lesiones. Cambios degenerativos de la columna dorsal. Reservorio en región pectoral derecha con catéter con extremo distal en vena cava superior. En los cortes visibles del abdomen no se observa cambios significativos respecto de tomografía de 25 enero de 2017.

Impresión diagnóstica:
Nódulos pulmonares bilaterales de naturaleza indeterminada. Leve enfisema pulmonar y signos de enfermedad pulmonar intersticial con escasa fibrosis. Ateromatosis aorto-coronaria.